INFORME DE TC DE TÓRAX

HALLAZGOS:
Adecuada contraste en arteria pulmonar y las ramas principales, no identificando defectos de llene sugerentes de tromboembolismo. Corazón de tamaño normal, sin signos de sobrecarga del VD. Algunas calcificaciones valvulares aórticas. Pericardio sin derrame. Tronco de la arteria pulmonar de calibre normal, mide 28mm. Tubo traqueal bien posicionado. Tráquea y bronquios principales permeables. No se han agregado focos de condensación. Nódulos pulmonares sin cambios. Leve derrame pleural derecho y laminar izquierdo, que han disminuido discretamente. Persisten algunas atelectasias parciales de ambos lóbulos inferiores, aunque de menor cuantía. Aorta de calibre conservado, con placas parcialmente calcificadas aórticas y de troncos supraaórticos. Engrosamiento parietal del origen del tronco arterioso braquiocefálico, sin cambios respecto a estudio previo. Catéter venoso central con extremo distal en unión cavo atrial. Sonda enteral con extremo distal en abdomen. No se identifican adenopatías mediastínicas. No se observan lesiones óseas destructivas. Vía venosa central derecha con extremo distal insinuado en aurícula derecha.

IMPRESIÓN DIAGNÓSTICA:
Estudio sin hallazgos de trombo embolismo pulmonar agudo. Disminución del leve derrame pleural bilateral. Nódulos pulmonares sin cambios. Tronco de la arteria pulmonar de calibre normal. Ateromatosis aórtica y de vasos supraaórticos. Engrosamiento del tronco arterioso braquiocefálico, que si bien puede ser de origen ateromatoso considerar controlar de estimarse necesario.